TOMOGRAFÍA COMPUTADA DE TÓRAX
HALLAZGOS: Tráquea permeable. Se observa masas hiliares derechas de hasta 39mm que se asocian a estenosis de los bronquios para los lóbulos superior, medio e inferior derechos. Opacidades reticulares en los lóbulos superiores e inferior izquierdo. Se observan nódulos de hasta 8mm en el lóbulo inferior izquierdo y de 14mm en el lóbulo inferior derecho. Atelectasia del lóbulo inferior derecho y de casi la totalidad del lóbulo medio. Severo derrame pleural derecho. Corazón de tamaño normal. Grandes vasos mediastínicos de trayecto normal. Se observa la vena cava superior con contenido hipodenso. Múltiples adenopatías mediastínicas, cervicales y supraclaviculares, la mayor para traqueal derecha de 19mm. Esqueleto torácico sin lesiones traumáticas ni infiltrativas evidentes.
IMPRESIÓN: Masas hiliares derechas asociadas a estenosis bronquial ipsilateral con atelectasia del lóbulo inferior derecho y gran parte del medio. Contenido hipodenso en la vena cava superior que podría corresponder a trombo o ser de origen tumoral. Severo derrame pleural derecho. Nódulos pulmonares bilaterales. Adenopatías cervicales, supraclaviculares y medistínicas. Opacidades reticulares bilaterales de aspecto inespecífico.